Informe de TC de tórax
Hallazgos: Adecuado contraste de la arteria pulmonar y ramas principales. No se observa defectos de llene sugerentes de trombos. Tronco de la arteria pulmonar aumentado de calibre hasta 37 mm. Corazón de tamaño conservado, con una relación VD-VI menor de 1. Gruesas calcificaciones en el anillo mitral y en el plano valvular aórtico. Calcificaciones coronarias. Aorta torácica de calibre conservado, permeable, con placas de ateroma parietales parcialmente calcificadas, así como en troncos supraaórticos. No se observa hematomas parietales ni flap de disección. Linfonodos mediastínicos normales. No se observa derrame pleural. Vía área principal permeable. No se observa focos de condensación. Atelectasias subsegmentarias en língula y lóbulos inferiores. Pequeño nódulo periférico de 2 mm en el segmento apical del lóbulo superior derecho. No se observa nódulos sospechosos. Esquelete torácico sin lesiones destructivas.
Impresión diagnóstica: Examen sin evidencias de tromboembolismo pulmonar. Dilatación del tronco de la arteria pulmonar, que pudiera estar en contexto de hipertensión pulmonar. Signos de valvulopatía mitroaórtica. Ateromatosis cálcica aorto-coronaria y de troncos supraaórticos.